Tomografía computada de tórax

Antecedentes clínicos:
Lesión del lóbulo superior derecho visualizado en radiografía. Fiebre.

Hallazgos:
Tráquea y bronquios permeables. Engrosamiento bronquial bilateral mayor en el lóbulo superior derecho. Extenso foco de condensación y vidrio esmerilado en el lóbulo superior derecho que compromete la región más superior y posterior, con signos de necrosis y excavación. Se aprecian dos zonas de necrosis, la mayor de ellas de 30 mm. La condensación contacta ampliamente con la superficie pleural, sin signos de compromiso de la pared. Bandas atelectásicas basales bilaterales. Escasos focos de vidrio esmerilado en el lóbulo superior izquierdo. No se observan nódulos pulmonares sospechosos. Quiste del espacio aéreo en el pulmón derecho de 44 mm, central de pared fina. No se observa derrame pleural. Aorta torácica y arteria pulmonar de calibre conservado. No se observan signos de TEP. Corazón de tamaño normal. Adenopatías mediastínicas derechas e hiliares, homogénea, de hasta 12 mm de diámetro. No se observan lesiones óseas destructivas o infiltrativas.

Impresión:
Extensa condensación pulmonar superior derecha excavada, que impresiona corresponder a un compromiso infeccioso. Adenopatías mediastínicas e hiliares, posiblemente reactivas. Quiste del espacio aéreo pulmonar derecho. Se sugiere controlar.